Informe de TC de tórax
Hallazgos: Árbol tráqueo-bronquial principal permeable. Grandes vasos mediastínicos de trayecto y calibre normal. Han desaparecido las dos imágenes nodulares de aparición reciente descritas en examen previo en el segmento anterior del lóbulo superior derecho (posiblemente correspondían a impactación mucosa de vía aérea pequeña). Los restantes nódulos pulmonares (todos menores de 5 mm) no presentan variaciones. No se observa derrame pleural. No se observa linfonodos mediastínicos aumentados de tamaño. Corazón de tamaño normal.
Impresión diagnóstica: Pequeños nódulos pulmonares menores de 1 cm de diámetro estables en tamaño. Desaparición de dos imágenes nodulares de aparición reciente en el lobulo superior derecho.